HALLAZGOS: Árbol tráqueo-bronquial principal permeable. Grandes vasos mediastínicos de trayecto y calibre normal. Ateromatosis cálcica del arco aórtico. Pulmones bien insuflados, sin sombras de condensación ni nódulos. Áreas de enfisema centrolobulillar y paraseptal, de predominio en ambos lóbulos superiores. Opacidades lienales de aspecto residual en la língula y el lóbulo medio. No se observa derrame pleural. No se observa linfonodos mediastínicos aumentados de tamaño. Corazón de tamaño normal.
IMPRESIÓN DIAGNÓSTICA: Enfisema pulmonar. Aterosclerosis aórtica.